TOMOGRAFÍA COMPUTADA DE TÓRAX

HALLAZGOS:
Árbol traqueobronquial principal permeable. Nódulo de 4 mm en el segmento superior del LII (imagen 82), de 3 mm en el segmento posterior del LSD, y de 5 mm, de base pleural en el segmento basal posterior del LID (imagen 87), sin cambios con respecto a estudio previo. No han aparecido nuevos nódulos. No se observan imágenes de condensación. Atelectasias subsegmentarias en LM y lóbulos inferiores. Superficie pleural sin alteraciones. Mínima cantidad de líquido pericárdico, sin cambios. Corazón de tamaño normal. Grandes vasos mediastínicos de calibre y trayecto normales, permeables. Leve ateromatosis cálcica aórtica. No se observan linfonodos aumentados de tamaño en el mediastino. No se observan lesiones traumáticas ni destructivas en el esqueleto toráxico. Reservorio de quimioterapia en pared toráxica derecha con extremo distal del catéter en vena cava superior.

IMPRESIÓN DIAGNÓSTICA:
Nódulos pulmonares sin cambios con respecto a estudio previo.